TOMOGRAFÍA COMPUTADA DE TÓRAX

HALLAZGOS:
Adecuado contraste de la arteria pulmonar y sus ramas principales. Defectos de llene y dilatación de las ramas arteriales pulmonares para los segmentos basal posterior del lóbulo inferior derecho y basal anteromedial del lóbulo inferior izquierdo y algunas ramas subsegmentarias bibasales, compatibles con trombos. Tronco arterial pulmonar de calibre normal. Corazón de tamaño conservado, con adecuada relación entre sus cámaras. No se observa derrame pericárdico. Aorta torácica de calibre normal. Persiste trombo que ocupa parcialmente el lumen de la vena yugular interna derecha. La vena braquiocefálica es filiforme, se encuentra permeable. También hay una imagen hipodensa excéntrica en la vena cava superior, sugerente de trombo. Leve cantidad de líquido en el mediastino anterior, con algunas burbujas de gas, compatible con cambios postquirúrgicos. No se observa colecciones mediastínicas delimitadas. No se identifica adenopatías mediastínicas. Derrame pleural bilateral leve a moderado, a derecha presenta bordes convexos. Vía aérea principal permeable. Atelectasias en banda y opacidades en vidrio esmerilado bibasales. Atelectasia parcial del lóbulo inferior izquierdo. Catéter central izquierdo con extremo distal en el tronco venoso braquiocefálico izquierdo. Clips quirúrgicos mediastínicos. Alambres de esternotomía bien alineados. No se observa lesiones óseas infiltrativas.

IMPRESIÓN DIAGNÓSTICA:
Tromboembolismo pulmonar de aspecto agudo bilateral segmentario y subsegmentario, sin signos de sobrecarga ventricular derecha. Derrame pleural bilateral moderado, a derecha con signos de loculación. Cambios postquirúrgicos en mediastino anterior. Trombosis parcial de venas yugular derecha y cava superior.